Hallazgos: Árbol traqueobronquial principal permeable. No se observan focos de condensación. Nódulo pulmonar sólido de 19 mm (imagen 145) en segmento basal posterior de lóbulo inferior derecho. Dos nódulos calcificados en el segmento apical posterior del lóbulo superior izquierdo (imágenes 68 y 77) de aspecto benigno. Superficies pleurales y pericardio sin alteraciones. Corazón de tamaño normal. Ateromatosis parcialmente calcificada de la aorta torácica. Grandes vasos mediastínicos de calibre y trayecto conservado. Esqueleto torácico sin evidencia de lesión traumática ni infiltrativa. Bocio tiroideo.
Impresión diagnóstica: Nódulo pulmonar del lóbulo inferior derecho de aspecto metastásico. Pequeños granulomas calcificados izquierdos. Bocio tiroideo.